TC de tórax
Hallazgos: Examen técnicamente adecuado, con buena opacificación de la arteria pulmonar y sus ramas. No se observan defectos de llene en el árbol arterial pulmonar compatibles con trombos. Tronco de la arteria pulmonar de 22 mm de diámetro. Cámaras cardiacas de tamaño conservado, con relación VD/VI < 1. Grandes vasos mediastínicos permeables y de trayecto conservado. No se observan linfonodos mediastínicos aumentados de tamaño. Ateromatosis de la aorta torácica con placas de superficie irregular en segmento descendente. Superficies pleurales y pericardio sin alteraciones. Árbol traqueo-bronquial principal permeable. Tubo traqueal bien posicionado, sin cambios respecto a estudio previo. Parénquima pulmonar presenta moderado enfisema de distribución preferente centrolobulillar y predominio en lóbulos superiores. Persiste en algunas imágenes de impactación mucosa bronquial. Sonda enteral por esófago torácico con extremo distal dirigido hacia abdomen. No se observan linfonodos mayores de 10 mm. Catéter venoso subclavio derecho con extremo distal en vena cava superior. Se ha retirado catéter venoso subclavio izquierdo y yugular Esqueleto torácico sin lesiones traumáticas ni infiltrativas evidentes.
Impresión: Examen sin evidencias de tromboembolismo pulmonar. El resto del examen no muestra cambios significativos a consignar.